TC DE TÓRAX
DESCRIPCIÓN DE HALLAZGOS: Vía aérea principal permeable. No se observa focos de condensación ni nódulos pulmonares. No se observa derrame pleural. Superficie pleural lisa. Grandes vasos mediastínicos permeables y de calibre conservado. Corazón de tamaño normal, no se observa derrame pericárdico. Linfonodos mediastínicos e hiliares de tamaño normal. Escaso tejido tímico en mediastino anterior, posiblemente por hiperplasia. Aumento de tamaño del lóbulo tiroideo derecho, por un nódulo heterogéneo de aproximadamente 18 mm. No se observa lesiones óseas destructivas.
IMPRESIÓN DIAGNÓSTICA: Sin evidencia de diseminación secundaria torácica. Nódulo tiroideo derecho.